Hallazgos: Traquea y bronquios principales de calibre conservado y permeable. Arco aórtico y tronco de arteria pulmonar de calibre normal. Corazón de tamaño normal. No se observa derrame pericárdico. No se observa derrame pericardico. No se observa adenopatías mediastínicas Parénquima pulmonar de adecuada transparencia, con un área de vidrio esmerilado mal definida en el segmento de la língula. Pequeño nódulo en vidrio esmerilado de 5 mm en el segmento medial del LID. Leve neumotórax apical superior izquierda. No se observa derrame pleural. En ventana ósea no se observa rasgo de fractura.
Impresión diagnóstica: Minimo neumotórax apical laminar izquierdo. Pequeña área en vidrio esmerilado en segmento lingular que pudiera corresponder a contusion.